TC DE TÓRAX

HALLAZGOS:
Árbol traqueo bronquial principal permeable. Como variante anatómica se identifica pequeño bronquio traqueal para el segmento apical del lóbulo superior derecho, sin cambios. No se observa focos de condensación ni mayores de 4 mm. Persisten algunas bronquiectasias quísticas aisladas en el segmento superior del lóbulo inferior derecho, sin cambios. Finas densidades lineales periféricas en las regiones basales de ambos pulmones, inespecíficas, sin cambios. No se observa derrame pleural. Corazón de tamaño normal. Pericardio sin alteraciones. Grandes vasos mediastínicos de calibre y trayecto normal. No se observa linfonodos mediastínicos aumentados de tamaño. Cambios degenerativos de la columna dorsal, con imagen esclerótica en el cuerpo vertebral de T-11, compatible con foco de enostosis. Reservorio de quimioterapia en hemitórax derecho con catéter con extremo distal en aurícula derecha.

IMPRESIÓN DIAGNÓSTICA:
Control de cáncer de colon, sin evidencias de diseminación intratorácica. Bronquiectasias focales en el lóbulo inferior derecho, sin cambios.